Tomografía computada de tórax

Hallazgos:
Examen con artefacto de movimiento. Arteria pulmonar permeable, de calibre normal. No se observan defectos de llenado sugerentes de tromboembolismo pulmonar. Aorta permeable, de calibre normal. Corazón de tamaño normal. No se observa derrame pericardico. Árbol tráqueo-bronquial principal permeable. Opacidades en vidrio esmerilado en lobulo superior derecho. Leve derrame pleural izquierdo asociado a atelectasias subsegmentarias basales izquierdas. Derrame pleural derecho laminar. No se observa linfonodos mediastínicos aumentados de tamaño. Fractura por aplastamiento del cuerpo vertebral D6 con material cementante, con abombamiento del muro vertebral posterior. Barras de fijación y tornillos transpediculares en columna dorsal.

Impresión:
Examen sin signos de tromboembolismo pulmonar. Opacidades en vidrio esmerilado en lobulo superior derecho que pueden estar en contexto infeccioso. Leve derrame pleural bilateral.